TC de tórax
Descripción de hallazgos: Árbol tráqueo-bronquial principal permeable. Grandes vasos mediastínicos de trayecto y calibre normales. Pulmones bien insuflados. Múltiples nódulos bilaterales de distribución y tamaño azarosos, en vidrio esmerilado y focos de condensación, sin mayor cambio respecto a examen previo. No se observa derrame pleural. No se observa linfonodos mediastínicos aumentados de tamaño. Esqueleto toráxico sin alteraciones. Corazón de tamaño normal.
Impresión: Cáncer pulmonar con múltiples focos bilaterales sin cambios significativos respecto a examen previo.